TOMOGRAFÍA COMPUTADA DE TÓRAX

HALLAZGOS:
Vía aérea principal permeable. Pulmones hipoinsuflados. Opacidades parenquimatosas en los lóbulos inferiores, mayores a derecha, posiblemente atelectásicas. Múltiples nódulos pulmonares sólidos bilaterales de distribución al azar que varían en tamaño entre 4 y 16 mm. No se observa derrame pleural ni neumotórax. Grandes vasos mediastínicos de trayecto y calibre conservados. Linfonodo paratraqueal inferior derecho de 14 mm. Corazón de tamaño normal.

IMPRESIÓN DIAGNÓSTICA:
Nódulos pulmonares bilaterales compatibles con implantes secundarios. Adenopatía paratraqueal inferior derecha.